TC de tórax

Hallazgos:
Árbol tráqueo-bronquial principal permeable. Pulmones bien insuflados, sin imágenes de nódulos. Opacidades lineales residuales en segmento lingular inferior. No se observa derrame pleural. Grandes vasos mediastínicos de trayecto y calibre normal. Corazón de tamaño normal. Leve cantidad de líquido pericárdico. Linfonodos paratraqueales, supraclaviculares y axilares izquierdos levemente aumentados de tamaño.

Impresión:
Pequeñas adenopatías paratraqueales, supraclaviculares y axilares izquierdos.